Hallazgos:
Arbol traqueobronquial principal de calibre normal y permeable. Pulmones bien insuflados, no se observan condensaciones. Fino patrón intersticial reticular fino, subpleural, de predominio basal bilateral. Nódulo de 4 mm en el lóbulo medio. No hay derrame pleural ni neumotórax. Grandes vasos de calibre conservado, permeables. Corazón de tamaño normal sin derrame pericárdico. Imagen nodular de 12 mm, paratraqueal izquierda espontáneamente hiperdensa, que realza con el medio de contraste. Nódulo tiroideo izquierdo de 11 mm de diámetro mayor.

Impresión:
Enfermedad pulmonar intersticial difusa inicial, sin características típicas de UIP. Puede corresponder a una NSIP. Nódulo tiroideo izquierdo. Nódulo paratraqueal superior izquierdo de aspecto inespecífico ¿adenopatía? Se sugiere evaluar con ultrasonido.